TC de tórax

Descripción de hallazgos:
Traquea y bronquios principales permeables. Campos pulmonares bien expandidos. No hay condensaciones. No hay signos de enfermedad de vía aérea pequeña. Se observan nódulos pulmonares en los siguientes segmentos: · Anterior del LSD: 2 mm. · Anterior del LSD: 3 mm · Lateral del LM: 2 mm · Cisura menor: 3 mm · Lingular inferior: 4 mm. No se observa derrame pleural. Corazón de tamaño normal. No hay derrame pericardico. Arteria pulmonar de calibre normal, mide 22 mm, sin identificarse defectos de llene en ramas principales. No se identifican linfonodos mediastínicos aumentados de tamaño.

Impresión:
Nódulos pulmonares bilaterales, de naturaleza indeterminada.